Tomografía computada de tórax
Descripción de hallazgos: Árbol traqueo-bronquial principal permeable. Leve neumotórax apical derecho, con tubo de drenaje que ingresa por cuarto espacio intercostal derecho, de trayecto anterior. Pulmones adecuadamente insuflados, sin imágenes de condensación ni nódulos. Persisten las pequeñas bullas subpleurales apicales derechas, de hasta 4 mm. Superficies pleurales y pericardio sin alteraciones. Corazón de tamaño normal. Grandes vasos mediastínicos de trayecto y calibre normales. El tronco de la arteria pulmonar mide 22 mm. No se observan linfonodos mediastínicos aumentados de tamaño. Esqueleto torácico sin lesiones traumáticas ni infiltrativas evidentes. Enfisema de partes blandas de pared torácica dereca, en relación al ingreso del tubo, y cervical posterior, con presencia de gas extradural. Pequeñas hernias diafragmáticas posteriores, con contenido adiposo.
Impresión: Pequeñas bullas subpleurales apicales derechas, sin cambios significativos respecto a examen previo. Leve neumotórax derecho.